TC de tórax
Hallazgos: Tráquea y bronquios principales permeables. Campos pulmonares sin imágenes de condensación. Pequeñas nódulos pulmonares (al menos 5) no mayores de 3 mm. Tenue enfisema centro lobulillar de predominio en lóbulo superior derecho. Grandes vasos mediastínicos de calibre y trayecto conservados. No se observan linfonodos mediastínicos aumentados de tamaño. Superficie pleurales y pericárdica sin alteraciones. No se observa derrame pleural ni neumotórax. Corazón de tamaño normal. Estructura ósea torácica sin evidencias de lesiones traumáticas ni infiltrativas. Esteatosis hepática. Lesión hipodensa en el espesor del músculo dorsal ancho izquierdo, de 31 mm con densidad en rango adiposo.
Impresión: Leve enfisema pulmonar. Pequeños nódulos pulmonares de naturaleza indeterminada, con mayor probabilidad un hallazgo benigno. Lesión de estirpe lipomatosa dorsal izquierda.